Informe de TC de tórax
Descripción de hallazgos: Tráquea y bronquios permeables, de calibre normal. Leve derrame pleural derecho asociado a engrosamiento pleural y algunas burbujas en su interior. Escaso componente intracisural mayor. Leve condensación atelectásica adyacente al derrame. En el hemotórax izquierdo no se observan alteraciones. Grandes vasos de trayecto y calibre conservado. Corazón de tamaño normal. Leve derrame pericárdico. Linfonodos hiliares de tamaño normal. Linfonodo mediastínico superior levemente aumentado de tamaño. Leve enfisema subcutáneo.
Impresión diagnóstica: Derrame pleural derecho y neumotórax tabicado leve. Condensación subpleural adyacente al derrame. Leve derrame pericárdico. Leve enfisema subcutáneo derecho.